TC de tórax

Descripción de hallazgos:
Tráquea y bronquios principales permeables. Pulmones adecuadamente insuflados. No se observan focos de condensación ni nódulos pulmonares mayores a 5 mm. Pleura y pericardio sin alteraciones. Corazón de tamaño límite superior normal, con calcificaciones en el trayecto de las arterias coronarias. Aorta y grandes vasos mediastínicos de trayecto y calibre normal. No se identifican linfonodos mediastínicos mayores de 10 mm. Espondilosis dorsal.

Impresión diagnóstica:
Examen sin evidencias de nódulos pulmonares sospechosos. Aterosclerosis coronaria.